TOMOGRAFÍA COMPUTADA DE TÓRAX

HALLAZGOS:
Examen limitado por hipoinsuflación y artefacto de movimiento respiratorio. Vía aérea principal permeable. No se observa imágenes de condensación. Pequeño nódulo pulmonar para cisural de 3 mm a derecha. Nódulo en vidrio esmerilado en la periferia del segmento superior del lóbulo inferior izquierdo, de aproximadamente 6 mm (imagen 102). No se observa derrame pleural ni neumotórax. Grandes vasos mediastínicos de calibre normal. Corazón de tamaño normal. No se observa linfonodos mediastinicos aumentados de tamaño. Pequeñas imágenes hipodensas tiroideas izquierdas de 2 mm.

IMPRESIÓN:
Pequeña oapcidad nodular izquierda en vidrio esmerilado, de naturaleza indeterminada. Pequeño nódulo pulmonar derecho, paracisural que puede corresponder a linfonodo intrapulmonar. Se sugiere controlar.